Hallazgos:
Árbol tráqueo-bronquial principal permeable. Grandes vasos mediastínicos de trayecto y calibre normales, con algunas placas de ateroma parietales en aorta y troncos supraaórticos. En el segmento anterior del lóbulo superior derecho se identifica una imagen nodular sólida, de contornos espiculados, que mide aproximadamente 19 x 11 mm. Nódulo sólido de 4 mm en segmento lingular inferior. Opacidades reticulares y en vidrio esmerilado pulmonares bilaterales, de predominio basal y periférico, asociadas a bronquiectasias y bronquiolectasias por tracción. No se observa panalización. Leve derrame pleural derecho, asociado a irregularidad y calcificaciones en la superficie pleural No se observa linfonodos mediastínicos aumentados de tamaño. Corazón de tamaño normal. Leve derrame pericárdico distribuido en lado derecho. Esófago aumentado de calibre, con contenido líquido-aéreo. Numerosas imágenes escleróticas en cuerpos vertebrales, cabezas humerales y esternón Reservorio de quimioterapia con catéter con extremo en vena cava superior.

Impresión:
Nódulo sólido pulmonar derecho de aspecto neoplásico. Signos de enfermedad pulmonar difusa con elementos de fibrosis. Nódulo sólido lingular de naturaleza indeterminada. Leve derrame pleural derecho y calcificaciones pleurales derechas (antecedente de pleurodesis). Imágenes escleróticas en cuerpos vertebrales, húmeros y esternón que pudieran corresponder a implantes secundarios. Dilatación de esófago, probablemente en contexto de enfermedad de base.